Hallazgos: Árbol tráqueo-bronquial principal permeable. Grandes vasos mediastínicos de trayecto y calibre normal. Pulmones bien insuflados. Multiples opacidades parcheadas en vidrio esmerilado bilaterales asociado a patron reticular y broncograma aereo. Algunas opacidades de mmorfologia ovalada. No se observa derrame pleural. No se observa linfonodos mediastínicos aumentados de tamaño. Corazón de tamaño normal. Esteatosis hepática.
Impresión: Hallazgos altamente sugerentes de neumonia multifocal COVID 19 - patron tipico. Esteatosis hepática.